Tomografía computada de tórax

Descripción de hallazgos:
Árbol traqueo-bronquial principal permeable. Vidrio esmerilado difuso de predominio central asociado a engrosamiento septal liso difuso de predominio en el lóbulo superior derecho. Disminución del derrame pleural bilateral, actualmente leve y mayor a derecha. Determina atelectasias pasivas de segmentos posteriores de lóbulos inferiores. Atelectasia de la língula. No se observan focos de condensación ni nódulos. Cardiomegalia secundaria a dilatación auricular bilateral. Leve - Moderado derrame pericárdico. Dilatación del tronco de la arteria pulmonar, mide 36 mm. Ateromatosis aórtica mixta. No se observan linfonodos mediastínicos aumentados de tamaño. Esqueleto torácico sin lesiones traumáticas ni infiltrativas evidentes. Cambios degenerativos de columna vertebral Nódulos tiroideos sin cambios.

Impresión:
Signos de edema pulmonar. Derrame pleural bilateral leve. Derrame pericárdico leve - moderado. Cardiomegalia. Dilatación del tronco arteria pulmonar. Ateromatosis aórtica.